Descripción de hallazgos: Árbol traqueo-bronquial principal permeable. Leve engrosamiento de la pared bronquial asociado a pequeñas bronquiectasias cilíndricas en los lóbulos inferiores y segmento medial del lóbulo medio. No se identifica foco de condensación. Varios nódulos pulmonares bilaterales sólidos y subsólidos, el mayor de ellos de 6 mm en el segmento lingular (imagen 163). Tenue vidrio esmerilado periférico en los lóbulos inferiores, inespecífico. Superficies pleurales y pericardio sin alteraciones. Corazón de tamaño normal. Grandes vasos mediastínicos de trayecto y calibre normales. No se observa linfonodos mediastínicos aumentados de tamaño. Linfonodos hiliares derechos calcificados. Leve acuñamiento anterior del cuerpo vertebral T12. Tiroides de tamaño aumentado.
Impresión: Pequeñas bronquiectasias bilaterales. Nódulos pulmonares bilaterales de naturaleza indeterminada. Acuñamiento de T12. Bocio.